HALLAZGOS: Examen técnicamente adecuado, con buena opacificación de la arteria pulmonar y sus ramas. No se observan defectos de llene en el árbol arterial pulmonar compatibles con trombos. Tronco de la arteria pulmonar de 32 mm de diámetro, sin cambios significativos respecto estudio previo. Corazón de tamaño aumentado a expensas de las cámaras cardíacas izquierdas. Relación VD/VI < 1. Calcificaciones de la válvula aórtica. Aorta torácica ascendente aumentada de calibre, mide 41 mm y aorta torácica descendente mide hasta 32 mm, sin cambios significativos. Mínima ateromatosis cálcica en el arco aórtico. Linfonodos mediastínicos de tamaño normal. Superficies pleurales y pericardio sin alteraciones. Árbol traqueo-bronquial principal permeable. No se identifican focos de condensación. Nódulo pulmonares en segmento lateral del lóbulo medio (imagen 177), en el segmento basal lateral del lóbulo inferior derecho (imagen 198 y 217) y en el LII (imagen 176 y 195), sin cambios significativos. Esqueleto torácico sin lesiones. Se identifica menor tamaño y densidad de imagen nodular suprarrenal izquierda, mide aproximadamente 26 x 32 x 50 mm (previamente 34 x 37 x 72 mm), espontáneamente densa en examen previo, compatible con hematoma antiguo. Resto sin cambios.
IMPRESIÓN: Examen sin evidencias de tromboembolismo pulmonar. Dilatación aneurismática de la aorta ascendente y descendente, sin cambios. Aumento del calibre del tronco de la arteria pulmonar, lo que puede estar en contexto de hipertensión pulmonar. Cardiomegalia. Calcificaciones de válvula aórtica. Nódulos pulmonares bilaterales de naturaleza indeterminada. Mínima ateromatosis aórtica. Aumento del volumen suprarrenal izquierdo sugerente de hematoma antiguo.